Informe de TC de tórax
Hallazgos: Pulmones hipoinsuflados. Traquea y bronquios principales permeables. No se identifican nódulos sospechosos ni condensaciones pulmonares. Superficies pleurales lisas. Corazón de tamaño normal. Pericardio sin alteraciones. Grandes vasos mediastínicos de calibre normal. El tronco de la arteria pulmonar mide 21 mm. Placas de ateroma calcificadas en aorta torácica, ramas supraaórticas y arterias coronarias. No se visualizan linfonodos mediastínicos aumentados de tamaño. Nódulo hipodenso tiroideo derecho de 7 mm. No se identifican lesiones óseas destructivas.
Impresión diagnóstica: Ateroesclerosis aortocoronaria. Nódulo tiroideo derecho.